Informe de TC de tórax

Hallazgos:
Pulmones hipoinsuflados. Tráquea y bronquios principales permeables. No se observan focos de condensación. Atelectasias bibasales. No se observa nódulos pulmonares sospechosos. Leve derrame pleural derecho. Grandes vasos mediastínicos de trayecto normal. La vena yugular interna derecha es de menor calibre. La aorta ascendente mide 34 mm y el tronco de la arteria pulmonar mide 23 mm. Ateromatosis cálcica aórtica. Calcificación del velo valvular aórtico. Corazón de tamaño algo aumentado de tamaño, a expensas de la aurícula izquierda. Pericardio fino. Calcificaciones en arterias coronarias. Múltiples adenopatías supraclaviculares, axilares, retropectorales y mediastínicas, estás última a nivel paratraqueal superior e inferior de predominio derecho, subaórtico, subcarinales, prevasculares e hiliares bilaterales, destacando un conglomerado paratraqueal derecho de 60 x 45 x 62 mm. No se observan lesiones óseas destructivas.

Impresión diagnóstica:
Múltiples adenopatías supraclaviculares, axilares, mediastínicas e hiliares, compatibles con diagnóstico de referencia. Leve derrame pleural derecho. Ateromatosis cálcica aórtica y coronaria.